Tomografía computada de tórax
Hallazgos: Vía aérea principal permeable. No se observa condensaciones ni nódulos sospechosos. Bandas atelectásicas bibasales. No se identifica derrame pleural. Nódulos tiroideos bilaterales, uno de ellos con calcificación periférica en el lóbulo izquierdo. Grandes vasos mediastínicos de calibre conservado. Corazón de tamaño normal, no se observa derrame pericárdico. Tampoco se observan adenopatías ni lesiones óseas.